Informe de TC de tórax
Descripción de hallazgos: Se logra adecuado contraste a nivel de arteria pulmonar y sus ramas segmentarias. No se identifican defectos de llene endoluminales compatibles con trombos. Arteria pulmonar de calibre normal, mide hasta 22 mm de diámetro maximo. La relación ventrículo derecho - ventrículo izquierdo es menor a 1. Aorta toráxica, troncos arteriales supra aorticos y arteria pulmonar de calibre normales y permeables. Corazón de tamaño normal, sin derrame pericardico. Árbol tráqueo-bronquial principal de calibre normal y permeable. Pulmones bien insuflados, sin un foco de condensación evidente. Múltiples nódulos pulmonares bilaterales todos menores de 10 mm, de naturaleza indeterminada. Moderado neumotórax izquierdo. Moderado derrame pleural basal derecho. No se observa linfonodos mediastínicos mayores a 10 mm. Moderado enfisema del tejido celular subcutáneo. Extenso neumoperitoneo asociado a la presencia de liquido libre intrabdominal probablemente secundario a perforación intestinal.
Impresión: Examen negativo para tromboembolismo pulmonar actual. Moderado neumotórax izquierdo. Moderado derrame pleural basal derecho. Múltiples nódulos pulmonares bilaterales de naturaleza indeterminada. Extenso neumoperitoneo asociado a presencia de liquido libre probablemente secundario a perforación intestinal. Se deriva al paciente al servicio de urgencia.